Informe de TC de tórax

Hallazgos:
Persiste extenso derrame pleural derecho loculado, con algunas burbujas de gas en su interior. Se ha instalado catéter pleural derecho ubicado en receso costofrénico lateral. No se ha agregado derrame pleural izquierdo. Importante atelectasia del lóbulo inferior derecho, lóbulo medio y segmento posterior de lóbulo superior derecho. Múltiples microcalcificaciones en los lóbulos inferiores siguiendo el intersticio perilobulillar y peribroncovascular. Banda atelectásica en lóbulo inferior izquierdo. No se han agregado áreas de condensación. Corazón de tamaño normal. Arteria pulmonar de calibre conservado. Aorta de calibre y trayecto normales. Se ha instalado catéter venoso yugular derecho con extremo distal en vena cava superior. Pequeña adenopatía en cadena mamaria interna derecha inferior. No se han agregado otras adenopatías hiliares ni mediastínicas. No se han agregado lesiones óseas destructivas. Persiste cambio degenerativo dorsolumbares. Hemangioma en cuerpo vertebral de T7. Secuelas de fracturas costales izquierdas. Engrosamiento parietal concéntrico estenosante del ángulo hepático del colon mal definido en este estudio no contrastado, sin observarse un plano de clivaje adiposo entre este segmento del colon y la superficie diafragmática derecha.

Impresión:
Extenso derrame pleural derecho loculado de similar cuantía respecto del control previo del 15 de julio del 2018. Engrosamiento parietal del ángulo esplénico del colon, que puede ser de origen neoplásico, posiblemente fistulizado al espacio pleural derecho. Se sugiere complementar con el estudio contrastado. Osificaciones dendriformes en los lóbulos superiores. Pequeña adenopatía mamaria interna derecha.